Informe de TC de tórax

Descripción de hallazgos:
Adecuado contraste arteria pulmonar y ramas principales. No se observa defectos de llene sugerentes de trombos. Tronco arterial pulmonar mide 31 mm. Corazón aumentado de tamaño a expensas de las aurículas y del VD, con una relación VD - VI mayor a 1. No se observa trombos intracavitarios. Calcificaciones coronarias y en planos valvulares aórtico y mitral. No se observa derrame pericárdico. Aorta torácica permeable, con extensas placas de ateroma parietales parcialmente calcificadas y en troncos supraaórticos. No se observa hematoma intramural ni flap de disección. Linfonodos mediastínicos de hasta 15 mm en la región paratraqueal inferior derecha. Derrame pleural bilateral moderado, mayor a derecha, con densidad de agua. Vía aérea principal permeable. Atelectasia parcial de los lóbulos inferiores, língula y lóbulo medio. Engrosamiento septal bilateral asociado a algunas opacidades tenues en vidrio esmerilado. No se observa nódulos pulmonares sospechosos. Pequeño nódulo de 5 mm periférico en el lóbulo inferior derecho. Tiroides aumentada de tamaño, con múltiples nódulos bilaterales. Esqueleto torácico sin lesiones infiltrativas. Disminución de altura cuerpos vertebrales dorsales medios e inferiores.

Impresión:
Sin evidencias de tromboembolismo pulmonar. Derrame pleural bilateral moderado. Signos de edema intersticial pulmonar. Atelectasias bilaterales. Cardiomegalia. Adenopatías mediastínicas. Ateromatosis aortocoronaria y de troncos supraaórticos. Bocio nodular.